Informe de TC de tórax

Hallazgos:
Árbol tráqueo-bronquial principal permeable. Estructura vasculares mediastínicas sin alteraciones, salvo algunas placas cálcicas en las paredes aórticas. Tronco de la arteria pulmonar de calibre normal. No se observa linfonodos mediastínicos aumentados de tamaño. Pulmones discretamente hipoinsuflados. No se observa masas ni nódulos pulmonares. Finas bandas atelectásicas en ambos lóbulos inferiores. No se observa derrame pleural. Cámaras cardíacas discretamente aumentadas de tamaño.